INFORME DE TC DE TÓRAX
HALLAZGOS: Artefactos movimientos tercio medio del tórax, que limita la observación de los nódulos ubicados en dicho nivel. Árbol traqueo-bronquial principal permeable. En el parénquima persisten los nódulos pulmonares bilaterales sin cambios de morfología ni tamaño. No han aparecido nuevos nódulos. Cambios quirúrgicos en el pulmón izquierdo. Trazas de enfisema centrilobulillar. No se observan imágenes de condensación. Pleura normal. Grandes vasos mediastínicos de calibre y trayecto conservado. Ateromatosis cálcica en arco aórtico y aorta descendente. Corazón de tamaño normal. Calcificaciones de arterias coronarias No se observan adenopatías mediastínicas. Pequeña hernia hiatal. Secuela de fractura en 3º arco costal izquierdo. No se observan lesiones infiltrativas evidentes en el esqueleto torácico Catéter de quimioterapia, con extremo distal en vena cava superior.
IMPRESIÓN: Nódulos pulmonares estables. Ateromatosis aorto coronaria.